HALLAZGOS:
Traquea y bronquios principales permeables. Pulmones insuflados, con densidad discretamente inhomogénea, lo que es más acentuado hacia los lóbulos inferiores. Opacidades planas compatibles con atelectasias subsegmentarias en ambas bases pulmonares. No observo áreas de consolidación, ni atelectasia lobar. La aorta torácica presenta moderada ateromatosis más acentuada en el arco. Arteria pulmonar aparece aumentada de calibre, mide 36 mm. Corazón aumentado de tamaño, con prótesis valvular mitral, gran aumento de calibre de la aurícula izquierda. No observo derrame pleural ni derrame pericárdico. Adenopatía mediastínica paratraqueal inferior derecha, de aproximadamente 16 mm. Incidentalmente se ve un nódulo en el lóbulo derecho de la tiroides. Ganglios calcificados en hilio pulmonar derecho.

IMPRESIÓN:
Signos de hipertensión pulmonar. Atenuación pulmonar “en mosaico” que puede ser manifestación de edema pulmonar. No observo atelectasia lobar actual, solo finas atelectasias subsegmentarias basales bilaterales. Cardiomegalia. Adenopatía mediastínica paratraqueal inferior, inespecífica.